Informe de TC de tórax

Hallazgos:
Árbol traqueo-bronquial principal permeable. Opacidades centrolobulillares en vidrio esmerilado de distribución peribroncovascular en lóbulo superior derecho y lóbulo medio. Opacidades lineales irregulares intralobulillares de predominio basal y periférico, sin cambios. No se observa panalización. Nódulo de 5 mm en el segmento apico-posterior del lóbulo superior izquierdo (imagen 62) sin cambios significativos. Tenues densidades micronodulares centrolobulillares periféricas en lóbulos superiores que pueden estar en relación con hábito tabáquico. Bandas parenquimatosas densas basales izquierdas. Superficies pleurales y pericardio sin alteraciones. Corazón de tamaño normal. Calcificación en el plano valvular aórtico. Grandes vasos mediastínicos de trayecto y calibre normales. No se observan linfonodos mediastínicos aumentados de tamaño. Esqueleto torácico sin lesiones traumáticas ni infiltrativas evidentes.

Impresión:
Nódulo pulmonar izquierdo de naturaleza indeterminada, sin cambios significativos. Signos de enfermedad intersticial leve, sin cambios. Opacidades en vidrio esmerilado que sugieren origen inflamatorio-infeccioso.